Informe de TC de tórax
Antecedentes clínicos: Observación tromboembolismo pulmonar. Síndrome febril en estudio.
Descripción de hallazgos: Adecuada opacificación de la arteria pulmonar y sus ramas principales. Tenue defecto de llene central en una rama subsegmentaria del segmento basal posterior del lóbulo inferior derecho, que puede corresponder a un trombo. Resto del árbol arterial pulmonar no muestra trombos. Corazón de tamaño normal, con normal relación de las cámaras ventriculares. No identifico trombos intracavitarios. Tronco de la arteria pulmonar de calibre normal, mide 24 mm. Aorta torácica de calibre normal en todos sus segmentos. Dilatación de la vena ácigos, lo cual estaba presente en estudio de 2017. Superficies pleurales y pericardio sin alteraciones. Vía aérea central principal permeable. No observo focos de condensación ni nódulos pulmonares sospechosos. Linfonodos mediastínicos de tamaño normal. Esqueleto torácico sin lesiones agresivas.
Impresión diagnóstica: Imagen sugerente de tromboembolismo pulmonar de una rama subsegmentaria basal posterior derecha, de aspecto reciente y sin signos de sobrecarga ventricular derecha. Dilatación de la vena ácigos.